Tomografía computada de tórax
Hallazgos: Tráquea y bronquios permeables, de calibre normal. Parénquima pulmonar de estructura conservada, sin nódulos ni focos de condensación. Superficies pleurales normales. Grandes vasos de configuración y calibre conservado. Corazón de tamaño normal. Linfonodos mediastínicos sin alteraciones.
Impresión diagnóstica: Examen sin hallazgos significativos.